TC de tórax
Hallazgos: Árbol traqueo-bronquial principal permeable, con leve engrosamiento bronquial. Pulmones adecuadamente insuflados, sin imágenes de condensación. Tenue opacidad en vidrio esmerilado en segmento posterior del lóbulo superior derecho, basal medial del lóbulo inferior derecho y en el lóbulo medio, este último peribronquial. Finas opacidades reticulares y nodulares subpleurales de predominio derecho y segmentos posteriores de ambos LII. No se observan algunos nódulos pulmonares mayores de 3 mm. Corazón de tamaño normal. Pericardio sin alteraciones. Grandes vasos mediastínicos de trayecto y calibre normales. Escasas calcificaciones en arco aórtico y vasos coronarios izquierdos No se observan linfonodos mediastínicos aumentados de tamaño. Glándula tiroides levemente aumentada de volumen. Pequeña hernia diafragmática posteriores con contenido adiposo. Esqueleto torácico sin lesiones traumáticas ni destructivas. Espondilosis dorsal multisegmentaria. En cortes visibles de abdomen se observan lesiones hepáticas hipodensas y redondeadas, la de mayor tamaño mide 32 mm (UH 3). Cálculos intravesiculares de hasta 13 mm.
Impresión: Tenues opacidades en vidrio esmerilado y nodulares en el pulmón derecho, de aspecto inflamatorio. Pequeños nódulos pulmonares bilaterales, de aspecto inespecíficos. Ateromatosis aortica y de vasos coronarios. Quistes hepáticos. Colelitiasis.